INFORME DE TC DE TÓRAX
DESCRIPCIÓN DE HALLAZGOS: La raíz aórtica de morfología normal, alcanzando 36 mm en la porción sinusal. La aorta ascendente mide 33 mm. El arco aórtico mide 23 mm, la aorta descendente torácica alcanza 21 mm. No se observan hematoma mural, disección ni formaciones aneurismáticas. Pequeña placa de ateroma calcificadas en el arco, no complicadas. Troncos supraaórticos con secuencia de origen convencional, permeables sin alteraciones. Las arterias coronarias presentan origen convencional, con significativa calcificación, mayor a lo esperado para la edad, el lumen no es valorable en esta adquisición no gatillada. Tronco pulmonar permeable de calibre conservado. Sus ramas segmentarias proximales se observan permeables. Corazón de tamaño conservado. No se identifican linfonodos mediastínicos, hiliares ni axilares aumentados de tamaño. Reservorio de quimioterapia pectoral izquierdo con extremo distal en vena cava superior. No se observa derrame pleural ni pericárdico. Tráquea y bronquios principales permeables. Discreto engrosamiento parietal bronquial y bronquiolar. No se identifican focos de condensación. Nódulo sólido de 3 mm, localizado en el segmento lateral del lóbulo medio (imagen 182). Fractura no desplazada del sexto arco anterior costal derecho, cercano a la unión costocondral, con engrosamiento de partes blandas adyacentes. Cambios degenerativos disco vertebrales dorsales.
IMPRESIÓN DIAGNÓSTICA: Fractura costal derecha. Estudio negativo para síndrome aórtico agudo y tromboembolismo pulmonar. Significativa ateromatosis coronaria, mayor a lo esperado para la edad.